Informe de TC de tórax

Hallazgos:
Árbol tráqueo-bronquial principal permeable. Grandes vasos mediastínicos de trayecto y calibre normales. Pulmones bien insuflados, sin sombras de condensación. 2 nódulos calcificados menores a 3 mm en segmento anterior de LSD y anteromedial de LII. No se observa derrame pleural. No se observa linfonodos mediastínicos aumentados de tamaño. Corazón de tamaño normal. Fractura conminuta de cuerpo vertebral T8 y elementos de fijación de columna dorsal.

Impresión:
Fractura antigua de columna dorsal . Sin evidencias de derrame pleural.